Hallazgos: Arbol tráqueo bronquial principal permeable. Nódulo de 10 mm. en segmento anterior del lóbulo superior izquierdo. Nódulo de 6 mm. en plano cisural mayor a izquierda. Nódulo de 12 mm. en segmento superior del lóbulo inferior izquierdo y dos nódulos de 11 y 6 mm. en segmento basal lateral de este mismo lóbulo. En segmento basal medial del lóbulo inferior derecho hay un foco de aumento en la densidad del parénquima con agrupamiento de las estructuras bronco vasculares, con características de cicatriz retráctil. No observo derrame pleural. No se observa adenopatía mediastínicas. Aorta y arteria pulmonar de calibre normal. Corazón de tamaño normal. No hay alteraciones pericárdicas. El arco anterior de la quinta costilla izquierda muestra una lesión lítica con aumento de partes blandas. Se observa múltiples imágenes nodulares hipercaptantes en el espesor del plano muscular pectoral izquierdo, un nódulo superficial a la escápula de 2.3 cm. y otro a nivel axilar bajo de 2.2 cm. Incidentalmente se observa aumento del tamaño del tiroides, difuso.
Impresión: Múltiples nódulos pulmonares con aspecto de implantes secundarios. Lesión lítica costal a izquierda y múltiples nódulos de partes blandas de la pared torácica izquierda en este mismo contexto. Bocio difuso.